Hallazgos: Tráquea y árbol bronquial principal permeable. Bronquiectasias varicosas en el segmento posterior del lóbulo superior derecho y otras bronquiectasias aisladas en el mismo lóbulo, asociadas a retracción de la pleura adyacente. Opacidades finas en vidrio esmerilado subpleurales bilaterales simétricas, sin bronquiolectasias por tracción ni panalización, posiblemente hipoventilatorias (paciente no puede colocarse en posición prono). Trazas de enfisema centrolobulillar. No se observa focos de condensación ni nódulos sospechosos. No se observa derrame pleural ni neumotórax. Corazón de tamaño normal. Calcificaciones coronarias. No se observa derrame pericárdico. Grandes vasos mediastínicos de trayecto y calibre normal. El tronco de la arteria pulmonar mide 26 mm. Ateromatosis calcificada del arco aórtico, vasos supraaórticos y aorta descendente. No se observa linfonodos mediastínicos aumentos de tamaño. Pequeña hernia hiatal por deslizamiento. Espondilosis dorsal. No se observan lesiones óseas de aspecto agresivo. Leve acuñamiento de cuerpos vertebrales dorsales medios.
Impresión diagnóstica: Bronquiectasias en el lóbulo superior derecho. Ateromatosis aórtica. Hernia hiatal.